Informe de TC de tórax
Hallazgos: Artefacto de movimiento que limita parcialmente el examen. Tráquea y bronquios principales permeables. Contenido endoluminal traqueal, posiblemente corresponda a secreciones. Ascenso del hemidiafragma izquierdo. Foco de condensación - atelectasia en segmentos basales del lóbulo inferior izquierdo. Tenue área de opacidad en vidrio esmerilado en el aspecto declive del segmento apical del lóbulo superior derecho. Leve engrosamiento de los septos y del plano cisural, de aspecto congestivo. Atelectasia bilaterales, con compromiso subsegmentario de los segmentos anterior del lóbulo superior derecho, medial del lóbulo medio y lingular inferior. Atelectasias en ambas bases pulmonares, mayores a izquierda. No se observan nódulos pulmonares de carácter sospechoso. Leve derrame pleural izquierdo. No se observa derrame pericárdico. Grandes vasos mediastínicos de calibre conservado. Arteria subclavia derecha aberrante. Placas ateromatosas calcificadas aórticas y en vasos supraaórticos. Corazón aumentado de tamaño a expensas de cavidades izquierdas. Calcificaciones en vasos coronarios. Stent coronario en DA. No identifico linfonodos mediastínicos mayores de 10 mm. Pequeños linfonodos prevasculares y periesofágicos es de hasta 6 mm. Esqueleto torácico sin lesiones de aspecto destructivo evidentes. Aumento de la cifosis dorsal y cambios degenerativos. Discreto hundimiento de la plataforma articular superior del cuerpo vertebral de T6. Estómago ascendido al tórax por gran hernia hiatal por deslizamiento. Escasas calcificaciones bilaterales en el parénquima mamario.
Impresión: Foco de condensación - atelectasia en el lóbulo inferior izquierdo. Tenue opacidad en vidrio esmerilado en el lóbulo superior derecho, que puede ser de origen congestivo. Parece menos probable inflamatorio infeccioso. Signos de congestión pulmonar. Ateromatosis aortocoronaria y de vasos supraaórticos. Cardiomegalia. Leve derrame pleural izquierdo. Hernia hiatal.